Informe de TC de tórax
Hallazgos: Catéter de hemodiálisis con extremo distal en auricula derecha. Árbol tráqueo-bronquial principal permeable. Grandes vasos mediastínicos de trayecto y calibre normal. Focos de consolidación pulmonar en segmentos basales, de ambos lóbulos inferiores asociado a disminución de volumen. Septo interventricular relativamente hiperdenso, que en el contexto podría traducir signos de anemia. Bandas atelectásicas basales izquierdas. Leve derrame pleural bilateral y derrame pericardico. No se observa linfonodos mediastínicos aumentados de tamaño. Corazón de tamaño normal.
Impresión: Focos de condensacion pulmonar basal bilateral con disminución de volumen. No se demuestra compromiso difuso que sugiera hemorragia alveolar. Signos de anemia.